Tomografía computada de tórax
Hallazgos: Examen con adecuada opacificación de la arteria pulmonar y sus ramas. No se identifican defectos de llene compatibles con trombos. Tronco de la arteria pulmonar mide 24 mm. Corazón de tamaño normal, con relación VD/VI menor a 1. Aorta de calibre normal, permeable. Ateromatosis aórtica leve. No se observa derrame pleural ni pericárdico. Persisten las adenopatías mediastínicas. Árbol traqueo-bronquial principal permeable. Traqueocele posterolateral derecho, no complicado. Neumonía multifocal de similar extensión y disminución de densidad de las opacidades peribroncovasculares y periféricas conocidas. Actualmente hacia lóbulos superiores y zonas medias predomina el vidrio esmerilado, mientras que hacia lóbulos inferiores persisten algunas imágenes de condensación y las bandas parenquimatosas. Similar distorsión de la arquitectura pulmonar y disminución de volumen, lo cual es más evidente en lóbulos inferiores. Resto sin cambios.
Impresión diagnóstica: Examen sin evidencia de tromboembolismo pulmonar. Extensa neumonía multifocal, de similar extensión y leve disminución en densidad de las opacidades pulmonares. Los signos descritos como elementos de organización persisten en este control.